Informe de TC de tórax
Hallazgos: Dilatación traqueal de hasta 30 mm. Los bronquios principales miden hasta 20 mm. Vía aérea permeable. No se observan focos de condensación ni nódulos sospechosos. Extensas aéreas de panalización macroquística de predominio basal, subpleural y periférico asociadas a retículo y bronquiectasias por tracción. Superficies pleurales y pericardio sin alteraciones. Corazón de tamaño normal. Tronco pulmonar mide 32 mm. Leve dilatación de aorta ascendente, mide 41 mm. Múltiples placas calcificadas en aorta torácica y vasos supraorticos. Adenopatía subaórtica de 11 mm, inespecífica. Ganglio subaórtico de 10 mm. Ganglio periesofágico de 9 mm. Esófago parcialmente distendido de contenido hidroaéreo. Esqueleto torácico sin lesiones de aspecto agresivo.
Impresión: Ganglios mediastínicos levemente aumentados de tamaño. Extensa enfermedad pulmonar difusa con patrón consistente con UIP. Traqueomegalia.